Antecedentes clínicos de neumonía. Se dispone de tomografía computada previa del 21 de diciembre del 2018 para comparar. Hallazgos. Tráquea y bronquios permeables. Colapso significativo de la vía aérea traqueal y bronquial en espiración. Resolución de múltiples focos condensantes pulmonares bilaterales, sin opacidades residuales significativas. Opacidad en banda retráctil de aspecto cicatricial en lóbulo superior derecho y lóbulo medio. Leve enfisema pulmonar sin cambios. Rellene bronquiolar distal pulmonar bilateral en ambos lóbulos superiores e inferiores. Algunos tapones en bronquios subsegmentarios. No se observan focos de condensación en la actualidad. Atrapamiento aéreo significativo del parénquima pulmonar en serie espiratoria. No se identifica derrame pleural. Corazón de tamaño normal. Arteria pulmonar de calibre conservado. Ateromatosis aortocoronaria tronco vasculares supraaórticos, sin cambios. Diminución de tamaño de adenopatías mediastínicas, persistiendo pequeña adenopatía paratraqueal derecha de 13 mm en la actualidad de significativa menor tamaño. No se observan otras adenopatías. Pequeña hernia hiatal por deslizamiento. No se han agregado lesiones óseas. Cambios degenerativos de columna dorsal. Colelitiasis sin variación.

Impresión:
Traqueo bronco malacia, asociada a significativo a atrapamiento aéreo en el parénquima. Resolución de focos condensantes pulmonares bilaterales. Algunos fenómenos de bronquiolitis exudativa en la actualidad. Bandas atelectásica cicatricial en lóbulo superior derecho y lóbulo medio. Mínimo enfisema pulmonar. Resto sin cambios respecto del control previo.